Antecedentes clínicos: Artritis reumatoidea. Tos productiva. Obs enfermedad pulmonar difusa.
Hallazgos: Tráquea y bronquios permeables, de calibre normal. No se observan focos de condensación o nódulos sospechosos. Escasas imágenes de enfisema en las regiones superiores. Fibrosis periosteofitaria en el lóbulo inferior derecho. No se observan signos de enfermedad pulmonar intersticial difusa. No se observa derrame pleural. Arteria pulmonar de calibre conservado. La relación arteria pulmonar / aorta es menor de 1. Corazón de tamaño normal. No se observan adenopatías hiliares o mediastínicas. Linfonodos cervicales inferiores y axilares normales. Estructura ósea sin lesiones destructivas o infiltrativas. Cambios degenerativos de columna dorsal. Esteatosis hepática difusa como hallazgo incidental.
Impresión: Enfisema pulmonar leve.